Tomografía computada de tórax
Descripción de hallazgos: Tráquea y bronquios principales permeables. Valoración del parénquima pulmonar limitada por artefacto de movimiento y adquisición en espiración. Tenue vidrio esmerilado peribroncovascular bilateral, mayor en los lóbulos inferiores, asociado a engrosamiento del intersticio axial. No se han desarrollado focos de condensación. Derrame pleural bilateral leve , mayor a izquierda, de densidad líquida, sin signos de loculación. Se asocia a atelectasias subsegmentarias pasivas en los aspectos posteriores de ambos lóbulos inferiores. Grandes vasos mediastínicos de calibre habitual. Leve ateromatosis en aorta descendente. El tronco de la arteria pulmonar mide 27 mm. Se ha instalado un catéter venoso epicutáneo subclavio derecho con extremo distal en vena cava superior. Corazón aumentado de tamaño, sin derrame pericárdico. Adenopatía paratraqueal inferior derecha sin cambios. Esqueleto torácico sin lesiones de aspecto agresivo. Se ha instalado una sonda enteral con extremo distal a nivel infradiafragmático. Pequeña hernia hiatal, no complicada. Ginecomastia bilateral.
Impresión: Derrame pleural bilateral leve, mayor a izquierda, no presente previamente. Algunos signos de congestión pulmonar. Resto del estudio sin variaciones significativas.